Informe de TC de tórax

Hallazgos:
Tubo endotraqueal a 30 mm a la carina, permeable. Se mantiene la oclusión por contenido hipodenso del bronquio para el lóbulo inferior izquierdo, y segmentarios basales. Atelectasia del lóbulo inferior izquierdo, con mínima reexpansión del parénquima pulmonar. Atelectasia parcial del lóbulo inferior derecho sin cambios significativos. Han disminuido de densidad y extensión los focos de relleno alveolar del lóbulo superior izquierdo, los segmentos apical y posterior del lóbulo superior derecho y en el lóbulo inferior derecho y lóbulo medio. No se observan nuevas opacidades pulmonares. Leve aumento del derrame pleural derecho con densidad de agua, sin evidenciar encapsulamiento. Similar extensión del derrame pleural izquierdo, de bordes lobulados y densidad heterogénea con algunas áreas hemáticas, en comparación al estudio previo ha disminuido significativamente la cantidad de gas en el espesor de la colección pleural izquierda, existiendo escasa burbujas en el aspecto anterior del seno costofrénico. Se han instalado dos drenajes pleurales a izquierda, uno ingresando en el espacio intercostal entre la 5° y 6° costilla por anterior y el otro ingresando por el espacio intercostal entre la 9° y 10° costilla, ambos con extremo distal bien posicionados. Grandes vasos mediastínicos permeables. Calcificaciones parietales aórticas y en los troncos supraaórticos. Corazón de tamaño aumentado. Calcificaciones coronarias. No ha aparecido derrame pericárdico. Adenopatías cervicales inferiores y mediastínicas sin cambios. No han aparecido lesiones óseas de carácter agresivo. Alambres de esternotomía continuos. Electrodos de monitorización epicárdicos. Catéter yugular derecho con extremo distal en aurícula derecha. Pequeño trombo no oclusivo en la vena yugular derecha. Cambios postquirúrgicos de revascularización miocárdica. Engrosamiento que no se lo tanto corresponde a un hematoma aplanado en torno al trayecto de los vasos mamarios internos izquierdos, sin cambios significativos. Marcapasos con caja en región pectoral izquierda, extremos de electrodos en orejuela derecha y vena interventricular anterior a través del seno coronario, electrodo epicárdico implantado en la región septal. Se ha instalado una sonda enteral con extremo distal en el cuerpo gástrico. Resto sin cambios.

Impresión diagnóstica:
colección pleural izquierda residual con menor cantidad de gas respecto a estudio previo, actualmente con dos tubos pleurales. Moderado derrame pleural derecho no complicado. Atelectasia parcial lobar inferior izquierda obstructiva, con leve reexpansión del parénquima. El resto del estudio sin nuevos hallazgos significativos que consignar.